TOMOGRAFÍA COMPUTADA DE TÓRAX

HALLAZGOS:
Árbol tráqueo-bronquial principal de calibre normal. Pulmones sin imágenes de condensación. Granuloma calcificado en el LSD y otro en el LSI. Atelectasias basales bilaterales subsegmentarias. No se observa derrame pleural. No se observa linfonodos mediastínicos aumentados de tamaño. Grandes vasos mediastínicos de trayecto y calibre normal. Corazón de tamaño normal. Hernia hiatal por deslizamiento sin cambios. Dos tenues nódulos tiroideos derechos como hallazgo incidental.

IMPRESIÓN DIAGNÓSTICA:
Sin hallazgos sugerentes de diseminación secundaria en el tórax. Hernia hiatal por deslizamiento sin cambios.